Informe de TC de tórax

Hallazgos:
Examen con buena opacificación de la arteria pulmonar y sus ramas, limitado por artefacto de movimiento en las bases. Se observa un defecto de llene central de una rama subsegmentaria para el segmento basal posterior del lóbulo inferior izquierdo, sugerente de trombo agudo. No se observan otros categóricos defectos de llene en el árbol arterial pulmonar compatibles con trombos. Tronco de la arteria pulmonar de 22 mm de diámetro. Cámaras cardiacas de tamaño conservado, con relación VD/VI < 1. Grandes vasos mediastínicos sin alteraciones. Catéter venoso central yugular derecho con extremo distal en vena cava superior, sin cambios. No se observan linfonodos mediastínicos aumentados de tamaño. Superficies pleurales y pericardio sin alteraciones. Árbol traqueo-bronquial principal permeable, con tubo traqueal con extremo distal a 29 mm de la carina. Reexpansión de ambos lóbulos inferiores, actualmente sólo se aprecian algunas bandas atelectasias subsegmentarias. Disminución en extensión de las opacidades alveolares, persistiendo algunas áreas bilaterales de vidrio esmerilado de distribución en parche y algunos focos de relleno alveolar periféricos. Aumento de la densidad ósea y secuelas de fracturas antes descritas, sin cambios. Sonda de alimentación con extremo distal en antro gástrico.

Impresión:
Examen limitado, con imagen compatible con trombo subsegmentario en el segmento basal posterior del lóbulo inferior izquierdo, sin signos de sobrecarga ventricular. Se sugiere controlar. Disminución del compromiso alveolar multifocal bilateral, de aspecto infeccioso. Atelectasias subsegmentarias de ambos lóbulos inferiores. Resto sin cambios.